Descripción de hallazgos:
Traquea y bronquios permeables y de calibre normal. Pequeño traqueocele derecho. Adyacente a la cisura menor se observa una opacidad nodular de 9 mm de diámetro, alargada, inespecífica, que pudiera corresponder a un bronquio ocupado con secreciones. No se observan focos de condensación ni derrame pleural. Grandes vasos de configuración y calibre conservado. Corazón de tamaño normal. No se observan linfonodos hiliares o mediastínicos aumentados de tamaño. Glándulas suprarrenales normales.

Impresión diagnóstica:
Opacidad nodular en el pulmón derecho que podría corresponder un bronquio dilatado con secreciones en su interior. Pequeño traqueocele.